Tomografía computada de tórax
Hallazgos: Vía aérea principal permeable. No se observan imágenes de condensación ni nódulos sospechosos. Opacidades en regiones posteriores, posiblemente hipoventilatorias. Nódulos sólidos cisurales bilaterales de hasta 7 mm a derecha (imagen 240), compatibles con linfonodos intrapulmonares. No se observa derrame pleural ni pericárdico. No se observa neumomediastino ni colecciones. Corazón de tamaño normal. Grandes vasos mediastínicos de calibre normal, permeables. No se observan adenopatías. No se identifican lesiones óseas de aspecto agresivo. Ocupación de la hipofaringe descrita en estudio de cuello.
Impresión: Examen de tórax sin hallazgos de significado patológico.